Hallazgos: Las medidas de la aorta son: 23 mm en la raíz aórtica; 36 mm porción sinusal; 30 mm unión sinotubular y 24 mm en la aorta ascendente. Prótesis endovascular que se origina desde el tronco braquiocefálico y se extiende hasta la cercanía del hiato aórtico. En el aspecto medial del segmento distal de la prótesis se identifica la fuga de contraste que conforma una laguna vascular de 4 mm. de grosor. La pared de la aorta a este nivel mide 36 mm. Distal a este nivel de la aorta torácica se observan cambios ateromatosos. Tenues calcificaciones en región sinusal aórtica. El tronco braquiocefálico y la arteria carótida común izquierda de normal trayecto y calibre, permeables. La arteria subclavia izquierda presenta ausencia de realce del medio contraste en fase arterial, con grado enlentecido fase venosa. Su origen se encuentra ocluido. Tronco de la arteria pulmonar de 23 mm. Corazón de tamaño normal. Calcificaciones en la región proximal de la arteria DA. No se identifica derrame pericárdico. No se identifica adenopatías mediastínicas. Vía aérea central permeable. Atelectasia subsegmentaria en el segmento anterior del lóbulo superior derecho. Opacidad en vidrio esmerilado apical izquierda de 10 mm (imagen 54). No se observan focos de condensación, derrame pleural o nódulos mayores de 5 mm. Esqueleto sin lesiones infiltrativas.
Impresión: Prótesis endovascular aórtica, con pequeño endoleak tipo 1 distal. Oclusión del origen de la arteria subclavia izquierda. Tenue opacidad en vidrio esmerilado en el lóbulo superior izquierdo, inespecífica. Ateromatosis calcificada aórtica y de vasos coronarios.